Tomografía computada de tórax
Hallazgos: Estructuras vasculares mediastínicas sin alteraciones. Corazón de tamaño normal. No se observa derrame pericardico. No se observan adenopatías mediastinicas. Traquea y bronquios principales permeables. Pulmones bien insuflados, sin imágenes de condensación. Banda cicatricial y material de sutura metálica en el segmento anterior del lóbulo superior izquierdo. Pequeños nódulos de 3 mm paracisural y subpleural en lóbulo superior derecho, sin variaciones al comparar con examen previo. No han aparecido nuevos nódulos pulmonares. No se observa derrame pleural.
Impresión: Control de nodulos pulmonares sin cambios respecto a examen previo.